DESCRIPCIÓN DE HALLAZGOS:
Árbol traqueo-bronquial principal permeable. Pequeño traqueocele posterolateral derecho. Persiste patrón reticular subpleural bibasal asociado a bronquielectasias por tracción, sin cambios. Los nódulos que se controlan no presentan cambios, salvo uno del lóbulo medio (imagen 200) de contorno irregular que ha aumentado a 15 mm (media 6 mm) y otro del segmento superior del LID que ha disminuido a 3 mm (media 6 mm). . Imagen quística de 10 mm en segmento lateral del lóbulo medio, sin cambios. No se observan nuevas lesiones. Corazón de tamaño conservado Grandes vasos mediastínicos de trayecto y calibre conservados. Aorta de trayecto y calibre normales. Tronco de la arteria pulmonar de 22 mm. No se observan linfonodos mayores de 10 mm. Esqueleto torácico con cambios degenerativos. Sin lesiones destructivas ni infiltrativas evidentes. Lesión de densidad grasa en músculo subescapular derecho sin cambios significativos

IMPRESIÓN DIAGNÓSTICA:
Crecimiento de nódulo en lóbulo medio de aspecto sospechoso (puede corresponder a lesión primaria o secundaria). Disminución de tamaño de un nodulo pulmonar del LID. . Resto del examen sin cambios